TC DE TÓRAX
HALLAZGOS: Examen técnicamente adecuado, con buena opacificación de la arteria pulmonar y sus ramas. De aspecto biliar de las centrales de las ramas de la arteria pulmonar izquierda para los segmentos anteromedial y posterior, compatible con trombos. Tronco de la arteria pulmonar de 21 mm de diámetro. Cámaras cardiacas derechas de tamaño aumentado, con relación VD/VI > 1. Grandes vasos mediastínicos sin alteraciones. No se observan linfonodos mediastínicos aumentados de tamaño. Superficies pleurales y pericardio sin alteraciones. Árbol traqueo-bronquial principal permeable. Pulmones adecuadamente insuflados, sin imágenes de condensación ni nódulos. Esqueleto torácico sin lesiones traumáticas ni infiltrativas evidentes.
IMPRESIÓN: Tromboembolismo pulmonar izquierdo, en las ramas para los segmentos anteromedial y posterior, de aspecto reciente, con sobrecarga ventricular derecha.